Informe de TC de tórax

Hallazgos:
Tráquea y bronquios principales permeables. No observo masas ni nódulos pulmonares sospechosos. No hay signos de derrame pleural ni de neumotórax. La aorta y la arteria pulmonar son de calibre normal y permeables. No hay adenopatías mediastínicas, axilares, ni supraclaviculares. Incremento difuso de la densidad del esqueleto visible.

Impresión:
Neoplasia de próstata, con extensa diseminación ósea. No hay variación significativa respecto a control previo. INFORME PACIENTE PROTOCOLO SEGÚN RECIST LESIONES TARGET : no hay LESIONES NO TARGET Nº Órgano Subsitio 1 lesiones oseas escleroticas esqueleto axuial Presente X Ausente Ä LESIONES NUEVAS: No hay /addendum 30-Jan-13 Addendum creado por [NOMBRE] Addendum: LESIONES NO TARGET NºÓrganoSubsitio 1 LESIONES OSEAS ESCLEROTICAS ESQUELETO AXIAL PRESENTE 2 PULMON SEGMENTOS BASALES LID AUSENTE